Descripción de hallazgos:
Artefacto de movimiento. Cánula traqueal que ingresa por la pared lateral derecha, su extremo distal a 45 mm de la carina. Mínimos cambios inflamatorios adyacentes a acceso de traqueostomía. Tráquea y bronquios principales permeables. Pulmones poco insuflados, no han aparecido focos de condensación. Engrosamiento septal liso asociado a opacidades en vidrio esmerilado, que pudiera ser debido a hipo insuflación. No ha aparecido derrame pleural ni pericárdico. Se han retirado catéteres venosos centrales derechos y se ha instalado vía venosa periférica izquierda con su extremo en vena cava superior, grande vasos mediastínicos de calibre y trayecto normal. Corazón de tamaño normal. No se observan adenopatías en mediastino. Sonda de alimentación con extremo distal en cámara gástrica. Resto del estudio sin cambios.

Impresión diagnóstica:
Opacidades pulmonares, posiblemente hipo ventilatorias. Resto del estudio sin cambios significativos.